Tomografía computada de tórax

Hallazgos:
Árbol tráqueo bronquial principal permeable. Pulmones adecuadamente insuflados. No se observa foco de condensación. En segmento medial del lóbulo medio se observa nódulo poligonal de 5 mm, sin cambios respecto a estudio previo (imagen 157), con aspecto de linfonodo intrapulmonar. No se observa otros nódulos. Superficies pleurales y pericardio sin alteraciones. Corazón de tamaño normal. La arteria carótida común izquierda se origina del tronco braquiocefálico (tronco bovino), como variante anatómica. Grandes vasos mediastínicos de calibre y trayecto normales. No se observa linfonodos mediastínicos aumentados de tamaño. Esqueleto torácico sin lesiones infiltrativas evidentes. Lesión lítica de aspecto no agresivo en el cuerpo vertebral T10, presente en examen previo.

Impresión diagnóstica:
Sin evidencia de diseminación secundaria.